TC DE TÓRAX
ANTECEDENTES: Obs neumonía, foco pulmonar no estudiado.
DESCRIPCIÓN DE HALLAZGOS: Artefacto por movimiento respiratorio y adquisición en espiración. Tráquea permeable, traqueostomía bien posicionada. Ocupación por contenido hipodenso de los bronquios para los lóbulos inferiores. Moderado derrame pleural bilateral, sin signos de organización. Atelectasia completa de los lóbulos inferiores y parcial de los segmentos posteriores de los lóbulos superiores. Imágenes en banda del lóbulo medio. Grandes vasos del mediastino de calibre conservado. Calcificaciones parietales aórticas y en troncos supraaórticos. Corazón aumentado de tamaño. Calcificaciones en arterias coronarias. Leve derrame pericárdico. No se observa adenopatías. Sonda enteral avanzada a abdomen. Catéter epicutáneo derecho con extremo distal en vena cava superior.
IMPRESIÓN DIAGNÓSTICA: Derrame pleural bilateral moderado. Atelectasia de lóbulos inferiores. Ateromatosis aortocoronaria. Cardiomegalia.